INFORME DE TC DE TÓRAX

ANTECEDENTES:
Cáncer cérvico-uterino y cáncer de recto tratados, hidroureteronefrosis, hipercalcemia maligna en estudio. Se cuenta con exámenes previos, última tomografía de julio de 2018.

HALLAZGOS:
Vía aérea principal permeable. No se observa focos de condensación ni nódulos de carácter sospechoso. Pequeño nódulo de 3 mm subpleural en la língula, inespecífico y sin cambios. Atelectasia parcial del lóbulo inferior izquierdo. Leve derrame pleural bilateral algo mayor a izquierda. Grandes vasos mediastínicos de calibre conservado. Placas de ateroma parcialmente calcificadas parietales en la aorta. Corazón de tamaño conservado. No se observa derrame pericárdico. No se observa adenopatías. Esqueleto torácico sin lesiones traumáticas o infiltrativas. Tiroides aumentada de tamaño, con nódulos hipodensos bilaterales.

IMPRESIÓN:
Leve derrame pleural bilateral mayor a izquierda. Ateromatosis aórtica. Bocio nodular.